Tomografía computada de tórax
Descripción de hallazgos: Arbol tráqueo bronquial principal permeable. Nódulos sólidos (dos) de hasta 4 mm. en el lóbulo medio (imágenes 13 y 12). Nódulo sólido de 4 mm. en el segmento anterior del lóbulo superior derecho. No se observan focos de condensación. Opacidades subpleurales en el aspecto decúbito probablemente secundarias a hipoinsuflación. Superficies pleurales y pericardio sin alteraciones. Corazón de tamaño normal. Grandes vasos mediastínicos de calibre y trayecto normales. La aorta ascendente tiene un diámetro de 32 mm, y la aorta descendente 27 mm. Calcificación muy fina en el plano valvular aórtico. No se identifican placas de ateroma calcificadas en la aorta torácica. No se observan linfonodos mediastínicos aumentados de tamaño. Esqueleto torácico sin evidencias de lesiones óseas traumáticas ni destructivas. No se observa contacto de estructuras cardíacas, o vasculares del mediastino con la cara posterior del esternón.
Impresión diagnóstica: Nódulos pulmonares en lóbulo superior derecho y lóbulo medio de aspecto indeterminado. Mínima calcificación de la válvula aórtica.